TC DE TÓRAX

HALLAZGOS:
Árbol tráqueo-bronquial principal permeable. Se observan numerosas bronquiectasias quísticas y varicosas en ambos campos pulmonares, algunas de ellas con signos de impactación mucosa y otros con niveles líquidos. Las de mayor tamaño se ubican en la língula. Se observa además algunas imágenes nodulares hipodensas en estrecha relación con estructuras bronquiales, pero sin una clara comunicación con ellas. Pulmon izquierdo disminuido de volumen. Focos de condensación periféricos en parches, bilateral Patrón en mosaico en lóbulos inferiores, sugerente de obstrucción de la vía aérea distal. Se observan numerosos nódulos calcificados de hasta 3mm de diámetro en ambos pulmones. No se observa derrame pleural. No se observa linfonodos mediastínicos aumentados de tamaño. Grandes vasos mediastínicos de trayecto y calibre normal. Aorta con calcificaciones parietales Corazón de tamaño normal. Esófago dilatado, con nivel hidroaéreo. Cifosis dorsal

IMPRESIÓN:
Numerosas bronquiectasias con signos de sobreinfección. Las imágenes nodulares peribronquiales de contenido hipodenso pueden corresponder a abscesos secundarios. Focos de condensación pulmonar periféricos. Nódulos calcificados, de características benignas.